Informe de TC de tórax

Descripción de hallazgos:
Artefacto de movimiento respiratorio y adquisición en espiración. Buena opacificación de la arteria pulmonar y sus ramas principales. No se observan defectos de llene en el árbol arterial pulmonar principal compatible con trombos. Tronco de la arteria pulmonar de diámetro normal, mide 29 mm. Cámaras cardíacas de tamaño conservado, con relación VD/VI menor a 1. Ateromatosis coronaria. Leve cantidad de líquido pericárdico. Aorta de calibre normal. Placas ateromatosas aórticas calcificadas. Linfonodos mediastínicos paratraqueales inferiores derechos, subaórticos y subcarinales de hasta 13 mm de diámetro menor. Linfonodos cervicales inferiores izquierdos de hasta 10 mm. Moderado derrame pleural bilateral con densidad de líquido, asociado a atelectasia pasiva de los segmentos basales. Árbol traqueo bronquial principal permeable. Pequeña imagen quística subpleural de 11mm en el lóbulo superior derecho, inespecífica. Pequeño foco de condensación periférico en segmento anterior del lóbulo superior derecho. No se observan nódulos sospechosos. Engrosamiento del intersticio periférico y axial bilateral, con algunas opacidades en vidrio esmerilado y de relleno alveolar. Catéter venoso central con extremo insinuado en aurícula derecha. Sonda enteral con extremo infradiafragmático. Aerobilia leve. Extensa osteolisis de la vértebra L1 e imagen erosiva de bordes escleróticos en la plataforma inferior de T10.

Impresión:
Examen sin evidencia de tromboembolismo pulmonar. Signos de edema pulmonar. Adenopatías mediastínicas. Moderado derrame pleural bilateral. Ateromatosis aórtica y coronaria. Compromiso lítico de L1 sin cambios e imagen erosiva de T10, inespecífica. /addendum 3-Dec-14 Addendum creado por [NOMBRE] Addendum: Dice: aerobilia leve. Debe decir: gas portal hepático, principalmente en lóbulo izquierdo.